Tomografía computada de tórax

Hallazgos:
Se logra adecuada opacificación de arteria pulmonar y sus ramas principales no identificando defecto de llene intraluminal sugerente de trombo. Tráquea y bronquios fuentes permeables. Tubo endotraqueal a 3,6 cm de la carina. Pulmones hipoinsuflados. Extenso derrame pleural bilateral con mayor a derecha. Se observan condensaciones de ambos lóbulos inferiores asociado a componente atelectásico. Corazón aumentado de tamaño. Prótesis valvular mitral. No se observan linfonodos mediastínicos aumentados de tamaño. Linfonodo paratraqueal inferior derecho calcificado. Suturas de esternotomía media.

Impresión:
Examen sin evidencias de tromboembolismo pulmonar actual. Derrame pleural moderado bilateral mayor a derecha. Condensaciones bibasales asociadas a componente atelectásico.